Informe de TC de tórax
Hallazgos: Árbol traqueo bronquial principal permeable, con algunas secreciones a nivel traqueal. Mínimo enfisema centrolobulillar y paraseptal bilateral, sin cambios. En este control se observa una resolución casi completa de las opacidades en vidrio esmerilado en los segmentos basales de los lóbulos inferiores, persistiendo sólo una tenue opacidad basal derecha. No se observan nódulos sospechosos. Superficies pleurales sin alteraciones. Corazón de tamaño normal. Pericardio sin alteraciones. Grandes vasos mediastínicos de trayecto y calibre conservados. Placas de ateroma calcificadas en arterias coronarias. No se observan linfonodos mediastínicos aumentados de tamaño. Cambios degenerativos en la columna dorsal y articulaciones costoesternales de las primeras costillas. Persiste nódulo tiroideo izquierdo de 18 mm.
Impresión diagnóstica: Examen sin cambios significativos al comparar con examen previo.